DESCRIPCIÓN DE HALLAZGOS: Árbol traqueo bronquial principal permeable. Signos de disminución del volumen pulmonar con extenso compromiso caracterizado por engrosamiento intersticial irregular y áreas de atenuación en vidrio esmerilado, de distribución preferentemente periférica y hacia las bases pulmonares con discreto gradiente cefalocaudal, con algunas áreas de respeto. No se observan nódulos pulmonares mayores de 3 mm. Superficies pleurales y pericardio sin alteraciones. Corazón de tamaño normal. Arteria pulmonar mide 29 mm de calibre. El resto de los grandes vasos mediastínicos es de trayecto y calibre normales. Placas ateromatosas parietales aórticas. Se observan algunas linfoadenopatías mediastínicas e hiliares, la de mayor tamaño paratraqueal izquierda de hasta 12 mm. No se aprecia derrame pleural ni neumotorax. Cambios degenerativos en la columna dorsal baja. En el aspecto posteroinferior del cuerpo de T10 se observa lesión de aspecto osteolítico, de contornos irregulares, que interrumpe la cortical a nivel del platillo vertebral inferior y en el muro posterior, observando imagen irregular, con densidad de partes blandas, que impresiona comprometer el canal raquídeo a este nivel.
IMPRESIÓN: Opacidades intersticiales irregulares difusas bilaterales, de predominio basal y periférico, con disminución de volumen secundaria, compatible con enfermedad pulmonar fibrosante. Dilatación de la arteria pulmonar. Linfoadenopatias mediastínicas e hiliares. Ateromatosis aórtica. Lesión osteolítica en cuerpo vertebral de T10, de aspecto tomográfico agresivo, se sugiere estudio con RM.